Informe de TC de tórax

Hallazgos:
Árbol traqueo-bronquial principal permeable. No se observan focos de condensación. Nódulo sólido de 7 mm en el segmento basal posterior de lóbulo inferior izquierdo (imagen 252). Nódulo de 3 mm adyacente a la cisura mayor izquierda (imagen 168). Pequeño nódulo de la cisura mayor derecha de 2 mm (imagen 152). Atelectasias subsegmentarias en el lóbulo superior derecho, ambos lóbulos inferiores, língula y lóbulo medio. Superficies pleurales y pericardio sin alteraciones. Corazón de tamaño normal. Grandes vasos mediastínicos de calibre y trayecto normales. Placas de ateroma calcificadas en el arco aórtico, origen de los vasos supraaórticos y en arterias coronarias. No se observan linfonodos mediastínicos aumentados de tamaño. Esqueleto torácico sin lesiones traumáticas infiltrativas evidentes. Hernia hiatal con ascenso de la unión gastroesofágica y el fondo gástrico. Pequeñas hernias diafragmáticas posteriores. Nódulo en el lóbulo tiroideo izquierdo de 19 mm.

Impresión:
Nódulo pulmonar basal izquierdo de naturaleza indeterminada. Ateromatosis aorto-coronaria. Hernia hiatal. Nódulo tiroideo izquierdo.